TC de tórax
Hallazgos: Vía aérea principal permeable. Leve aumento de tamaño del nódulo pulmonar ubicado en el segmento superior del LID, de 3 a 5 mm (imagen 162), el otro ubicado a derecha y los descritos a izquierda se mantienen de similar tamaño respecto a estudio previo. Donde se encontraba la opacidad en vidrio esmerilado en el lóbulo inferior derecho más bien se observa un tenue vidrio esmerilado subpleural, que persiste en adquisición en prono y también está presente, en menor medida, a izquierda. Aorta torácica y arteria pulmonar de calibre y trayecto conservado. Ateromatosis coronaria. Pleura y pericardio sin alteraciones evidentes. Corazón de tamaño normal. No se observa adenopatías hiliares o mediastínicas. Esqueleto torácico sin lesiones destructivas o infiltrativas. Disminución difusa de la densidad del hígado, compatible con esteatosis.
Impresión diagnóstica: Leve aumento de tamaño del nódulo ubicado en el LID. Vidrio esmerilado subpleural bibasal, que pudiera corresponder a enfermedad pulmonar difusa inicial. Resto sin cambios significativos.